Descripción de hallazgos: Vía aérea principal permeable. Tubo traqueal en posición baja, a 11 mm de la carina. No se observa focos de condensación, prácticamente se han resuelto las imágenes nodulares pulmonares descritas previamente. Atelectasia parcial de los lóbulos inferiores. Neumotórax laminar derecho, de menor cuantía. Leve derrame pleural bilateral, sin signos de organización. Persisten algunos cambios inflamatorios del tejido adiposo del mediastino visceral, con líquido laminar, han disminuido. También ha disminuido levemente de tamaño la colección periesofágica inferior derecha, actualmente tiene un diámetro mayor anteroposterior de 23 mm (25 mm en examen previo). Extenso enfisema de partes blandas de la pared toracoabdominal derecha. Dos drenajes pleuromediastínicos derechos sin cambios de posición. Han disminuido los cambios de aspecto inflamatorio de las partes blandas de la región cervical inferior, persistiendo sendas colecciones supraclaviculares anteriores líquidas, que no han variado significativamente. Moderada ascitis. El resto del estudio no presenta variaciones significativas.